TC DE TÓRAX

HALLAZGOS:
Moderado enfisema centro-lobulillar, mayor en las regiones superiores de ambos pulmones. En ambas bases pulmonares se observan múltiples opacidades nodulares centrolobulillares, asociado a una condensación en los segmentos lateral y posterior del lóbulo inferior izquierdo, hallazgos compatibles con un compromiso infeccioso del parénquima pulmonar. Se aprecian algunos focos de aumento de densidad en “vidrio esmerilado” de distribución peribronquial en los lóbulos superiores y lóbulo medio, que impresionan estar en el mismo contexto. Tráquea y bronquios permeables. Ateromatosis aórtica y de arterias coronarias. Corazón dentro de rangos normales. No se observan linfonodos hiliares o mediastínicos aumentados de tamaño.

IMPRESIÓN:
Hallazgos compatibles con compromiso infeccioso del parénquima pulmonar y la vía aérea distal. Moderado enfisema centrolobulillar y paraseptal. Ateromatosis aórtica y de arterias coronarias.